TC de tórax
Hallazgos: Adecuado contraste de la arteria pulmonar y sus ramas, no se observaron defectos de llenado compatibles con trombos. Tronco de la arteria pulmonar de calibre normal. Corazón de tamaño conservado, leve cantidad de líquido pericárdico. Aorta torácica de calibre normal. No se observa derrame pleural ni adenopatías. Vía aérea principal permeable. No se observan focos de condensación ni nódulos pulmonares de carácter sospechoso. Pequeño nódulo de 4 mm subpleural en el segmento basal lateral del lóbulo inferior izquierdo (236). Esqueleto sin lesiones óseas de aspecto agresivo. Lesión focal hepática hipodensa izquierda de 18 mm, puede corresponder a quiste.
Impresión: Sin evidencias de tromboembolismo pulmonar. Leve derrame pericárdico.